Tomografía computada de tórax
Hallazgos: Examen técnicamente adecuado, con buena opacificación de la arteria pulmonar y sus ramas. No se observan defectos de llene en el árbol arterial pulmonar compatibles con trombos. Tronco de la arteria pulmonar de calibre conservado, mide 25 mm de diámetro. Cámaras cardiacas de tamaño conservado, con relación VD/VI < 1. No se observa focos de condensación ni nódulos sospechosos. Resto sin cambios
Impresión: Examen sin hallazgos de tromboembolismo pulmonar.